Hallazgos:
Árbol traqueo-bronquial principal permeable. Pulmones adecuadamente insuflados, sin imágenes de condensación ni nódulos. Superficies pleurales y pericardio sin alteraciones. Corazón de tamaño normal. Grandes vasos mediastínicos de trayecto y calibre normales. Dilatación de arterias bronquiales hasta 3 mm, sin cambios. Linfonodos mediastínicos sin alteraciones. Leve aumento del tamaño de linfonodos hiliares derechos, sin cambios. Reservorio de quimioterapia en hemitórax derecho, con extremo distal del catéter en vena cava superior. No se observa lesiones óseas infiltrativas. Cambios degenerativos de la columna dorsal.

Impresión diagnóstica:
Examen sin evidencias de diseminación torácica.